DESCRIPCIÓN DE HALLAZGOS: No se dispone de exámenes previos para comparar. Tráquea y bronquios fuentes de calibre conservado, permeables. No se identifican linfonodos mediastínicos, hiliares ni axilares mayores de 10 mm. Corazón de tamaño normal, sin signos de derrame pericárdico. Estructuras vasculares de aspecto conservado Volúmenes pulmonares normales. Finas áreas de reticulación, de localización subpleural, en los segmentos anterior del lóbulo superior derecho y segmento lateral del lóbulo medio, compatibles con cambios post actínicos. Pequeño nódulo pulmonar de naturaleza indeterminada en segmento posterior del lóbulo superior derecho. Tenue opacidad en vidrio esmerilado cortical en el lobulo inferior derecho, de aspecto inespecifico. No se observan focos de condensación, masas ni engrosamientos septales. Tampoco se observa derrame pleural.